Tomografía computada de tórax

Hallazgos:
Árbol traqueo-bronquial principal permeable, con algunas secreciones en el lumen de la tráquea. Se ha instalado tubo endotraqueal con extremo distal a 25 mm de la carina. Focos de condensación y atelectasia, que comprometen las regiones posteriores lóbulos inferiores y, en menor medida, de los superiores. Pequeñas imágenes densas de distribución difusa en el parénquima de los lóbulos inferiores, inespecíficas. No se observa nódulos pulmonares sospechosos. Persisten algunos signos de edema intersticial en los lóbulos superiores. Derrame pleural laminar bilateral. Corazón de tamaño normal. Pericardio fino. Calcificaciones coronarias. Grandes vasos mediastínicos de trayecto normales y calibre normales. No se observa linfonodos mediastínicos aumentados de tamaño. Esqueleto torácico sin lesiones traumáticas ni infiltrativas evidentes. Vía venosa yugular derecha con extremo distal en vena braquiocefálica derecha. Aumento de densidad del tejido adiposo subcutáneo en pared toracoabdominal compatible con edema.

Impresión:
Condensación y atelectasia bibasales. Algunos signos de edema intersticial. Derrame pleural laminar bilateral. Ateromatosis coronaria.